HALLAZGOS: Tráquea y árbol bronquial principal permeable. Retículo y opacidades en vidrio esmerilado subpleurales bilaterales mayores hacia las bases y de predominio derecho, que no ceden con el prono, asociado a bronquiectasias por tracción en el lóbulo inferior derecho. El vidrio esmerilado es discretamente mayor que el retículo. No se observa panalización. Relativo respeto subpleural en la base derecha. No se observan focos de condensación ni nódulos mayores de 5 mm. Corazón de tamaño normal. Calcificaciones coronarias. No se observa derrame pericárdico. Grandes vasos mediastínicos de calibre y trayecto conservado. El tronco de la arteria pulmonar mide 26 mm. Ateromatosis calcificada del arco aórtico, vasos supraaórticos y aorta descendente. No se observa linfonodos mediastínicos de tamaño aumentado. Linfonodos hiliares bilaterales levemente aumentado de tamaño, el mayor de 11 mm de diámetro su eje corto. Espondilosis dorsal. No se observan lesiones óseas de aspecto residual. Clips quirúrgicos en lecho vesicular.
IMPRESIÓN: Enfermedad pulmonar intersticial con patrón radiológico indeterminado. Se sugiere considerar estudio histológico. Aterosclerosis aórtica y coronaria.